Hallazgos: Examen técnicamente adecuado, con buena opacificación de la arteria pulmonar y sus ramas. No se observan defectos de llene en el árbol arterial pulmonar compatibles con trombos. Tronco de la arteria pulmonar de 22 mm de diámetro. Cámaras cardiacas de tamaño conservado, con relación VD/VI < 1. Grandes vasos mediastínicos sin alteraciones. Como variante se identifica una vena cava superior persistente No se observan linfonodos mediastínicos aumentados de tamaño. Placas calcificadas aorticas Superficie del pericardio sin alteraciones. Derrame pleural laminar izquierdo Árbol traqueo-bronquial principal permeable. Pulmones adecuadamente insuflados, sin imágenes de condensación ni nódulos. Masa pulmonar , en el segmento superior del lóbulo inferior izquierdo que mide 30 x 20 x 50 mm en sus diámetros principales , se encuentra adyacente a pleura mediastinca, que no impresiona infíltrala, amputa algunos bronquios subsegmentarios. El aspecto medial del arco posterior de la octava costilla, se localiza adyacente, presenta expansión ósea y densidad heterogénea, con componente lítico. Imágenes hipodensas en el parénquima tiroideo, de hasta 4 mm.Nódulo sólido tiroideo derecho de 15 x 20mm., localizado a nivel caudal.
Impresión: Examen sin evidencias de tromboembolismo pulmonar. El hallazgo descrito en LII sugiere corresponder a una lesión neoplásica.Signos de compromiso óseo adyacente. Lesiones tiroídeas, se sugiere estudio ecográfico. Ateromatosis aortica